Informe de TC de tórax
Hallazgos: Tráquea y bronquios principales permeables. Nódulo no calcificado de 3 mm en segmento anterior del lóbulo superior derecho, y nódulo de 2 mm subpleural segmento apical del mismo lóbulo, ambos sin variaciones respecto a examen previo. Densidad nodular triangular en el plano cisural menor a derecha, sin variaciones significativas respecto a examen previo. Pequeños focos de enfisema de distribución subpleural y centro acinar en el campo pulmonar derecho. Banda parenquimatosa de aspecto atelectásico en língula y lóbulo inferior izquierdo. No observo derrame pleural. Aorta y arteria pulmonar de calibre normal. No se observa adenopatías mediastínicas. Estómago ascendido, retroesternal, de aspecto tomográfico normal.
Impresión: Control de Ca esofágico, sin variaciones significativas respecto al control previo.